Informe de TC de tórax

Hallazgos:
Arbol tráqueo bronquial principal permeable. Pulmones sin imágenes de condensación. Nódulo calcificado de 4 mm en el segmento posterior del lóbulo superior derecho, benigno. Superficies pleurales y pericardio sin alteraciones. Corazón de tamaño normal. Grandes vasos mediastínicos de trayecto y calibre normales. El tronco de la arteria pulmonar mide 27 mm. No se observan linfonodos mediastínicos aumentados de tamaño. Esqueleto torácico sin lesiones de aspecto agresivo.

Impresión:
Examen sin evidencias de diseminación intratorácica.